Tomografía computada de tórax
Hallazgos: Árbol tráqueo-bronquial principal permeable. Abundantes secreciones luminales, más visibles en la traquea distal, ambos bronquios principales y porción proximal de los bronquios de los segmentos inferiores izquierdos. Además de la presencia de imágenes de árbol en brote en el lóbulo medio derecho lingular y segmentos basales bilaterales. Pulmones regularmente insuflados, con opacidades de relleno alveolar de distribución peribroncovascular en segmento anterior del lóbulo inferior derecho que contactan la superficie pleural lateral y cisural adyacente, Nódulos con densidad en vidrio esmerilado menores de 8 mm en segmentos apical del lóbulo superior derecho y apicoposterior izquierdo Bandas atelectásicas bibasales. No se observa derrame pleural ni neumotórax. Se observa linfonodos mediastínicos de hasta 9 mm en localizaciones precarinal, prevascular, paracardiaco, mamario interno y preaorticos bajos. Corazón de tamaño normal. Grandes vasos mediastínicos de trayecto y calibre normal. Catéter venoso central subclavio derecho con su extremo distal visible en vena yugular interna ipsilateral.
Impresión: Pequeña area de relleno alveolar en lóbulo inferior derecho asociado a imagenes de arbol en brote, que dado los antecedentes clinicos podría estár en el contexto de cuadro infeccioso de diseminacion endobronquial, considerar TBC dentro de diagnósticos diferenciales. Nódulos en vidrio esmerilado apicales de aspecto inespecifico, se sugiere controlar en tiempo prudencial. Cateter venoso central derecho en posición anómala.